TOMOGRAFÍA COMPUTADA DE TÓRAX

DESCRIPCIÓN DE HALLAZGOS:
Vía aérea principal permeable. Pequeño divertículo traqueal posterolateral derecho. No se observa focos de condensación ni nódulos pulmonares de carácter sospechoso. Pequeño nódulo aparentemente endobronquiolar de 3 mm en el segmento medial del lóbulo medio, que no ha variado desde 2017. Pequeña malformación vascular de la periferia de la língula. No se observa derrame pleural ni nódulos pleurales. Grandes vasos mediastínicos permeables y de calibre conservado. Placas de ateroma predominantemente hipodensas parietales aórticas. Reservorio de quimioterapia subcutáneo pectoral izquierdo, con extremo de catéter insinuado en vena cava superior. Corazón de tamaño normal, no se observa derrame pericárdico. No se identificaron adenopatías. Pequeños nódulos hipodensos tiroideos. Sin lesiones óseas de carácter agresivo.

IMPRESIÓN:
Sin evidencia de diseminación secundaria y sin cambios significativos.